TC de tórax
Descripción de hallazgos: Árbol tráqueo-bronquial principal permeable. Grandes vasos mediastínicos de trayecto y calibre normal. Tronco de la arteria pulmonar de 29mm de diámetro. Pulmones bien insuflados, sin imágenes de condensación. Linfonodo cisural izquierdo de 5mm. No se observa derrame pleural ni pneumotórax. No se observa linfonodos mediastínicos aumentados de tamaño. Corazón de tamaño normal. No se observa derrame pericárdico. En ventana ósea no se identifican lesiones infiltrativas ni traumáticas.
Impresión: Examen sin hallazgos patológicos.